TC de tórax

Hallazgos:
Examen técnicamente adecuado, con buena opacificación de arteria pulmonar y de sus ramas. Ya no se observan los defectos de llene compatibles con trombos que se visualizaban en examen previo y que comprometían la rama principal pulmonar derecha, la arteria lobar superior derecha con sus ramas segmentarias - subsegmentarias y ramas para los segmentos basales posterior y superior del LID. No han aparecido nuevos defectos de llene en el árbol arterial pulmonar. Tronco de la arteria pulmonar de 23 mm de diámetro. Cavidades cardíacas derechas levemente aumentadas de tamaño, similar a estudio previo. Superficies pleurales y pericardio sin alteraciones. No se observan adenopatías mediastínicas. Vía aérea central permeable, con un pequeño traqueocele. No se observan imágenes de condensación ni nódulos de carácter sospechoso. Opacidades en banda y lineales bibasales, de aspecto atelectásico. Esqueleto torácico sin lesiones infiltrativas. Resolución de las fracturas costales izquierdas. Disminución de altura de las plataformas superiores de algunos cuerpos vertebrales torácicos bajos, sin cambios significativos.

Impresión:
Control de tromboembolismo pulmonar central y segmentario derecho, con signos de repermeabilización. Leve dilatación de cavidades cardíacas derechas.